Tomografía computada de tórax
Hallazgos: Vía aérea principal permeable. Opacidades parenquimatosas basales bilaterales, la nayor derecha, asociado a disminución de volumen, de aspecto atelectásico. No se observan nódulos de aspecto sospechoso. No se identifica derrame pleural ni pericárdico. Corazón de tamaño normal. Grandes vasos del mediastino de calibre normal, permeables. Arco bovino como origen de la arteria carótida común izquierda. Linfonodos mediastínicos de tamaño normal. Esqueleto torácico sin lesiones infiltrativas.
Impresión diagnóstica: Focos de condensación bibasales, posiblemente atelectásicos.